Tomografía computada de tórax
Descripción de hallazgos: Árbol tráqueo-bronquial principal permeable. Grandes vasos mediastínicos de trayecto y calibre normal. No se observa nódulos pulmonares No se observa derrame pleural. Linfonodos mediastínicos de tamaño normal. Corazón de tamaño normal.
Impresión diagnóstica: Examen sin signos sugerentes de diseminación intratoracica de su enfermedad de base